INFORME DE TC DE TÓRAX
DESCRIPCIÓN DE HALLAZGOS: Árbol traqueobronquial principal permeable. Engrosamiento de paredes bronquiales. Algunos nódulos sólidos bilaterales (imágenes 38, 40, 62, 63, 78, 82, 88, 111, 114), el mayor de 5 mm, de base pleural, ubicado en el segmento superior del LID. Atenuación en mosaico algo más evidente en espiración, inespecífico. Retículo, engrosamiento pleural, bandas parenquimatosas y bronquielectasias en el segmento medial de la língula, probablemente secundario a radioterapia. Resto de superficies pleurales y pericardio sin alteraciones. Corazón de tamaño normal. Calcificaciones coronarias. Grandes vasos mediastínicos de calibre y trayecto normales. Ateromatosis cálcica aórtica y de vasos supra aórticos. No se observan linfonodos mediastínicos aumentados de tamaño. Algunas áreas de pérdida del trabeculado en cuerpos vertebrales T12 y L1, escápulas, esternón y costales, que podrían corresponder a áreas de osteopenia o focos de diseminación secundaria de primario conocido. Para su mejor caracterización podría ser útil una resonancia magnética de columna. Signos de mastectomía izquierda.
IMPRESIÓN DIAGNÓSTICA: Nódulos sólidos bilaterales, de aspecto indeterminado. Cambios de aspecto post actínico en língula. Focos de pérdida de trabeculado en el esqueleto toráxico, que podrían corresponder a osteopenia o focos de sustitución de primario conocido.